Informe de TC de tórax
Hallazgos: Se identifica tejido con densidad de partes blandas la región cervical inferior y posterior, prevertebral y lateralizado a izquierda, mal delimitado, que se extiende aproximadamente desde el nivel de cartílago cricoides hasta el borde inferior de la glándula tiroides,, determina pérdida de los planos de clivaje adiposo se adyacentes y no se logra definir la pared ni el lumen del esófago a este nivel. Hacia anterior no se identifica un plano de clivaje en relación a la pared posterior de la tráquea y ejerce leve efecto de masa sobre esta. No se observa invasión de estructuras vasculares ni de los cuerpos vertebrales adyacentes. Vía aérea principal permeable. Leve enfisema paraseptal y trazas de enfisema centroacinar. Retículo periférico pulmonar bilateral, que compromete todo los lóbulos, sin panalización ni bronquiectasias por tracción. No se identifican focos de condensación ni nódulos sospechosos. Algunos nódulos calcificados pequeños periféricos benignos. No se identifica derrame pleural ni neumotórax. Corazón de tamaño normal. No se identifica derrame pericárdico. Grandes vasos mediastínicos de trayecto y calibre normales. Leve ateromatosis cálcica de la aorta. Adenopatía hiliar izquierda de 11 mm. No se observan adenopatías mediastínicas. No se identifica lesiones óseas traumáticas ni destructivas. Nódulos tiroideos, el mayor izquierdo de 9 mm.
Impresión: Lesión de partes blandas cervical inferior y posterior, que puede ser de origen neoplásico. Puede ser de utilidad complementar estudio con RM de cuello para mejor caracterización. Enfisema pulmonar y signos de enfermedad pulmonar intersticial con patrón indeterminado para neumonía intersticial usual. Pequeña adenopatía hiliar izquierda, inespecífica. Leve ateromatosis aórtica. Nódulos tiroideos.